Tomografía computada de tórax
Antecedentes: Neumonía asociada a la atención de salud. Linfoma no Hodgkin de células T, en quimioterapia.
Descripción de hallazgos: Vía aérea principal permeable. Han aparecido múltiples nódulos pulmonares sólidos bilaterales irregulares y extenso compromiso en vidrio esmerilado de predominio en ambos lóbulos inferiores y focos de condensación de los segmentos basales posteriores, el mayor a derecha. Se asocia a engrosamiento de los septos bilateral y bronquial. Los nódulos pulmonares sólidos descritos en estudio previo, de 7 mm en segmento posterior del lóbulo superior derecho (imagen 60), de 4 mm en la língula (imagen 203) y de 5 mm en el segmento basal anteromedial del lóbulo inferior izquierdo (imagen 205), persisten sin variación significativa de tamaño. Enfisema paraseptal leve. Derrame pleural laminar bilateral. Tronco de la arteria pulmonar dilatado, mide 37 mm. Aorta torácica de calibre conservado. Aumento de tamaño del VD. Mínimo derrame pericárdico. Adenopatía hiliares derechas y subcarinales de hasta 15 mm, que han aumentado de tamaño. Pequeña adenopatía en cadena mamaria interna derecha de 6 mm sin cambios. Otra adenopatía adyacente a la vena cava inferior de 14 mm. Esqueleto torácico sin cambios. Se ha resuelto la neumoraquia. Nódulo tiroideo derecho sin cambios.
Impresión: Han aparecido múltiples nódulos pulmonares bilaterales, compromiso extenso en vidrio esmerilado y focos de condensación de predominio en ambos lóbulos inferiores, de aspecto inflamatorio infeccioso. Considerar dentro de las posibilidades infección por hongos (aspergilosis). Hipertensión pulmonar. Leve derrame pericárdico y pleural bilateral. Adenopatías mediastínicas e hiliares derechas, que han aumentado de tamaño. Adenopatía en cadena mamaria interna derecha, estable. Resto del estudio sin nuevos hallazgos.